Antecedentes: Lesión submucosa esofágica distal. Obs leiomioma. Compresión extrínseca. By-pass gástrico. Artritis reumatoide. No se dispone de tomografía computada previa para comparar.
Hallazgos: Pulmones hipoinsuflados. Ascenso hemidiafragma derecho, de carácter inespecífico. Tráquea y bronquios de calibre normal, permeables. Pequeño divertículo traqueal. No se identifican áreas de condensación o nódulos mayores de 4 mm. Superficies pleurales normales. Corazón de tamaño normal. Arteria pulmonar de 31 mm, levemente dilatada. Aorta de calibre normal, con pequeña placa de ateroma calcificadas paredes. No se identifican adenopatías. Esófago distal con un grosor de 20 mm. El lumen esofágico distal en relación a la pared engrosada no es visible en este estudio. No se observan adenopatías regionales o signos de invasión de estructuras vecinas. Pequeña calcificación en la pared posterior. No se observan lesiones óseas.
Impresión: Engrosamiento focal en el esófago distal. Dilatación de la arteria pulmonar.